TC de tórax

Hallazgos:
Numerosos nódulos cavitados en ambos pulmones, los de mayor tamaño en el lóbulo inferior derecho, asociados a pequeña área de condensación en el parénquima pulmonar adyacente. Arbol traqueobronquial principal permeable. No se observan linfonodos mediastínicos aumentados de tamaño. No se observa derrame pleural. Cámaras cardiacas de tamaño normal. Defecto de llene periferico en el lumen de la vena yugular izquierda extendiendose hasta vena cava superior, compatible con trombo.

Impresión:
Embolos sépticos. Trombo en vena yugular izquierda y vena cava superior.